TC de tórax
Hallazgos: Árbol traqueo-bronquial principal permeable. Pulmones adecuadamente insuflados, sin imágenes de condensación ni nódulos. Superficies pleurales y pericardio sin alteraciones. Grandes vasos mediastínicos sin alteraciones. Linfonodos mediastínicos superiores cervicales inferiores, supraclaviculares y axilares bilaterales aumentados de tamaño, miden hasta 12 mm de diámetro. Corazón de tamaño normal. Incidentalmente se observan aumento del número de linfonodos retroperitoneales. Esqueleto torácico sin lesiones.
Impresión diagnóstica: Adenopatías mediastínicas, cervicales inferiores, supraclaviculares y axilares bilaterales.